Hallazgos:
Vía central permeable. Engrosamiento difuso de las paredes bronquiales e impactaciones mucosas en bronquios subsegmentarios de todos los lóbulos pulmonares. Múltiples opacidades micronodulares mal definidas en vidrio esmerilado de distribución centrolobulillar en ambos campos pulmonares, de predominio en lóbulos superiores. Leve enfisema paraseptal y centroacinar y algunos quistes aéreos en los lóbulos superiores. No se observa focos de condensación ni nódulos sospechosos. Superficies pleurales sin alteraciones. Corazón de tamaño normal. No se observa derrame pericárdico. Grandes vasos mediastínicos de trayecto calibre normales. Pequeñas placas ateroma cálcicas en aorta ascendente. No se observa adenopatías mediastínicas ni axilares. Leves cambios degenerativos de la columna dorsal baja. No se observa lesiones óseas destructivas.

Impresión:
Leve enfisema pulmonar y signos de bronquiolitis respiratoria relacionada al tabaco. Ateromatosis aórtica leve.